Informe de TC de tórax
Descripción de hallazgos: Árbol traqueo-bronquial principal permeable. No se observa imágenes de condensación. Nódulo ovalado subpleural de 3 mm en el segmento superior del lóbulo inferior izquierdo (imagen 119) con características de linfonodo. Fino reticulado bibasal de aspecto hipo ventilatorio. Superficies pleurales y pericardio sin alteraciones. Grandes vasos mediastínicos de trayecto y calibre normales. No se observan linfonodos mediastínicos aumentados de tamaño. Esqueleto torácico sin lesiones traumáticas ni infiltrativas evidentes.
Impresión diagnóstica: Sin hallazgos de significado patológico.